INFORME DE TC DE TÓRAX
HALLAZGOS: Tráquea y bronquios principales permeables, el trayecto distal de la tráquea y el bronquio principal derecho se encuentran parcialmente ocupados por contenido endoluminal espumoso, probablemente correspondiente a secreciones. En el parénquima pulmonar se observa opacidades reticulares periféricas y engrosamiento peribronquial, que pudiese estar en el contexto de un compromiso intersticial. No se observa áreas de condensación. Se observa nódulos no calcificados, uno de 8 mm en el lóbulo medio, uno de 5 mm en plano cisural menor a derecha. Pequeñas imágenes quísticas en ambos lóbulos superiores, probablemente correspondientes a área de enfisema. Aorta torácica levemente dilatada en la porción descendente, alcanzando un calibre de 3.2 cm. Corazón de tamaño normal, no observo alteraciones pericárdicas. El esófago torácico de características normales, con una sonda enteral en su interior. No observo derrame pleural. Extenso edema del tejido adiposo celular subcutáneo y mediastínico. No observo masas pulmonares que sugieran la presencia de primario a este nivel.